Informe de TC de tórax

Descripción de hallazgos:
Artefacto de movimiento lo que limita la evaluacion del examen. Traquea de calibre normal. Disminución de calibre de ambos bronquios principales (adquisición en espiracion) Arco aortico de calibre conservado con algunas placas de ateromatosis calcia no oclusivas. Ramas supraaortica de calibre normal, con arteria carotida comun izquierda rama de tronco braquiocefalico (Arco Bovino). Cavidades cardiacas de tamaño normal. No se observa derrame pericardico. Tronco de arteria pulmonar de calibre normal, de hasta 23 mm. Adenopatia subcarinal de hasta 16 mm de diámetro mayor. Derrame pleural masivo izquierdo con atelectasia pulmonar izquierda, persistiendo aireado parcialmente el lóbulo superior. Pulmon derecho de adecuada transparencia, sin focos de condensación. No se observa neumotorax En los cortes abdominales se observa nódulo sólido peritoneal en pared anterior de 20 mm de diámetro mayor y otro en el espacio pericardiofrenico de 19 mm. Higado disminuido de tamaño, de bordes nodulares. Moderada ascitis.

Impresión diagnóstica:
Derrame pleural masivo izquierdo con atelectasia pulmonar. Adenopatia subcarinal calcificada. Nodulos solidso pericardiofrenico y peritoneales